TC de tórax

Hallazgos:
Se logra adecuado contraste a nivel de arteria pulmonar y ramas segmentarias. Se observa defecto de llene en rama segmentaria basal anteromedial del lóbulo inferior izquierdo y rama para los segmentos basal posterior y lateral del lóbulo inferior derecho compatible con trombo. Arteria pulmonar a nivel de la bifurcación de calibre normal. Cámaras cardiacas de tamaño normal, sin desviación de septo y con relación VD/VI menor a 1. Árbol tráqueo-bronquial principal permeable. Grandes vasos mediastínicos de trayecto y calibre normal. Pulmones bien insuflados. No se observan focos de condensación ni nódulos mayores de 3 mm. No se observa derrame pleural. No se observa linfonodos mediastínicos aumentados de tamaño.

Impresión diagnóstica:
Signos de tromboembolismo pulmonar segmentario, sin signos de hipertensión pulmonar ni sobrecarga del ventrículo derecho.